TC de tórax
Descripción de hallazgos: Árbol traqueo-bronquial principal permeable. Áreas parcheadas bilaterales de vidrio esmerilado que comprometen todos los lóbulos pulmonares, con focos de condensación bibasales. No se observa derrame pleural. Pericardio con leve cantidad de líquido. Corazón de tamaño normal. Grandes vasos mediastínicos de trayecto y calibre normales. No se observan linfonodos mediastínicos aumentados de tamaño. Esqueleto torácico sin lesiones de aspecto destructivo. Colelitiasis.
Impresión diagnóstica: Hallazgos pulmonares altamente sugerentes de neumonía por COVID-19. Colelitiasis.